INFORME DE TC DE TÓRAX

HALLAZGOS:
Árbol tráqueo-bronquial principal permeable. Focos de condensación y áreas en vidrio esmerilado parcheados y difusos, de predominio periférico y basal No se observan nódulos sospechosos. Superficies pleurales y pericardio sin alteraciones. No se observa derrame pleural. Corazón de tamaño normal. Grandes vasos mediastínicos de trayecto y calibre normal. No se observa linfonodos mediastínicos aumentados de tamaño. .

IMPRESIÓN DIAGNÓSTICA:
Foco de condensación y vidrio esmerilado parcheados y difusos, hallazgos condiderados típicos de neumopatia COVID-19..